TC de tórax
Hallazgos: Árbol traqueo bronquial principal permeable. Aumento de calibre difuso de la porción intratoracica de la tráquea y sus bronquios principales. Opacidades reticulares intralobulillares, de distribución periférica, bilateral, asociadas a bronquiolectasias por tracción. En los lóbulos superiores se observa confluencia de lesiones pulmonares y engrosamiento pleural. No se observan evidentes fenómenos de panalización. No se observan imágenes de condensación ni nódulos de aspecto sospechoso. Nódulos calcificados biapicales de 6 mm, benignos Corazón de tamaño normal. No se observa derrame pericardico. Grandes vasos mediastínicos son de trayecto y calibre normales. Ateromatosis calcificada de la aorta y sus ramas coronarias y supra aórticas. No se observa linfonodos mediastínicos aumentados de tamaño. No se observa derrame pleural. Pequeña hernia hiatal por deslizamiento. Esqueleto torácico sin evidencias de lesión ósea destructiva.
Impresión: Enfermedad pulmonar difusa fibrótica, que por sus características, pudiera corresponder a una fibroelastosis pleuropulmonar. Ateromatosis aortocoronaria.